Hallazgos:
Examen técnicamente adecuado, con buena opacificación de la arteria pulmonar y sus ramas. No se observan defectos de llene en el árbol arterial pulmonar compatibles con trombos. El tronco de la arteria pulmonar mide 25 mm. Cámaras cardíacas de tamaño conservado, con relación VD/VI menor a 1. Grandes vasos mediastínicos de calibre sin alteraciones. No se observan linfonodos mediastínicos aumentados de tamaño. Superficies pleurales y pericardio sin alteraciones. Tráquea y bronquios principales permeables. No se observan imágenes de condensación pulmonar ni nódulos pulmonares mayores de 5 mm. Esqueleto torácico sin lesiones traumáticas ni infiltrativas evidentes.

Impresión diagnóstica:
Examen sin evidencia de tromboembolismo pulmonar.